TC de tórax
Descripción de hallazgos: Tráquea y bronquios principales permeables. No se observan focos de condensación. Defecto diafragmático posterior derecho compatible con hernia de Bochdalek. Atelectasias subsegmentarias bi basales. Pequeños nódulos pulmonares bilaterales, de 4 mm en segmento anterior del lóbulo superior izquierdo (Imagen 36), de 5 mm en el segmento basal anteromedial del LII (imagen91), de 3 mm en el segmento apical del LSD (imagen40 Pleura y pericardio normales. Corazón de tamaño normal. Tronco de la arteria pulmonar dilatado alcanza hasta 34 mm. Aorta de trayecto y calibre normal, con escasas placas calcificadas en sus paredes. Linfonodo retrocrural de 10 mm en su eje menor. Resto de linfonodos hiliares y mediastínicos, de tamaño y aspecto normal. En T10 se observa lesión lítica que destruye parte del cuerpo o pedúnculo, y apófisis transversa derecha, con una masa adyacente de partes blandas que se extiende en la zona paravertebral posterior derecha e invade parcialmente el canal medular. Pequeños nódulos tiroideos hipo densos.
Impresión diagnóstica: Lesión lítica y masa en T10 de aspecto metastásico. Nódulos pulmonares de naturaleza indeterminada. Arteria pulmonar dilatada lo cual puede estar en contexto de hipertensión pulmonar. Linfonodo retro crural de 9 mm.